TC de tórax
Hallazgos: Examen técnicamente adecuado, con buena opacificación de la arteria pulmonar y sus ramas. Se observan defectos de llene en las arterias segmentarias para los segmentos basal posterior y lateral del LID. Tronco de la arteria pulmonar de 22 mm de diámetro. Cámaras cardiacas de tamaño conservado, con relación VD/VI < 1. Grandes vasos mediastínicos sin alteraciones. Como variante anatómica se aprecia una arteria subclavia izquierda aberrante. Se observa adenopatía paratraqueal derecha, que mide hasta 13 mm, inespecífica. Superficies pleurales y pericardio sin alteraciones. Árbol traqueo-bronquial principal permeable. Artefacto por movimiento lo que limita la exploración del parénquima pulmonar, en estas condiciones los pulmones impresionan adecuadamente insuflados. No se observan nódulos mayores a 3 mm. Leve derrame pleural basal derecho, asociado a opacidad basal de base pleural en los segmentos basales posterior y lateral del LID. Opacidad atelectásica basal izquierda. Banda atelectásica subsegmenatria en el lóbulo medio. Esqueleto torácico sin lesiones.
Impresión: Tromboembolismo pulmonar de las arterias segmentarias para los segmentos lateral y posterior del LID, asociado a opacidad de base pleural en los mismo segmentos que impresiona corresponder más probablemente a un foco de infarto. Leve derrame pleural basal derecho. Atelectasia basal izquierda. Banda atelectásica subsegmentaria en el LM. Adenopatía paratraqueal derecha, inespecífica.